Tomografía computada de tórax

Hallazgos:
Árbol traqueo-bronquial principal permeable. No se observa focos de condensación. Mínimo enfisema centrolobulillar en el LSI, sin cambios. El nódulo descrito en el segmento medial del lóbulo medio (imagen 205) no ha presentado variaciones. No han aparecido nuevos nódulos. No se identifica derrame pleural ni neumotórax. Superficie pericárdica sin alteraciones. Corazón de tamaño normal. Grandes vasos mediastínicos de calibre y trayecto normales. No han aparecido adenopatías mediastínicas ni hiliares. Esqueleto torácico sin lesiones traumáticas ni infiltrativas evidentes. Reservorio de quimioterapia la región pectoral derecha, y catéter con extremo distal en la aurícula derecha.

Impresión:
Nódulo pulmonar derecho, estable.